Informe de TC de tórax
Hallazgos: Árbol tráqueo-bronquial principal permeable. Grandes vasos mediastínicos de trayecto y calibre normal. Dos nódulos pulmonares no calcificados en el segmento basal lateral del lobulo inferior derecho, de 2,5 y 3 mm. Pequeños engrosamientos nodulares en el plano de la cisura mayor a derecha. No se observa derrame pleural. No se observa linfonodos mediastínicos aumentados de tamaño. Corazón de tamaño normal.
Impresión diagnóstica: Pequeños nódulos pulmonares y engrosamientos pleurales de naturaleza indeterminada.